TC de tórax
Hallazgos: Examen técnicamente adecuado, con buena opacificación de la arteria pulmonar y sus ramas. No se observan defectos de llene en el árbol arterial pulmonar compatibles con trombos. Tronco de la arteria pulmonar de 36 mm de diámetro. Corazón de tamaño aumentado forma global, con relación VD/VI < 1. Grandes vasos mediastínicos de trayecto calibre normal. En situación paracardíaca derecha se identifica una lesión ovalada bien definida, hipodensa (13 UH) que mide 51 x 73 x 60 mm. No se observan linfonodos mediastínicos aumentados de tamaño. Moderado derrame pleural derecho. Leve cantidad de líquido pericárdico. Árbol traqueo-bronquial principal permeable. Pulmones hipoinsuflados, se identifican múltiples áreas de vidrio esmerilado de predominio basal, con patrón en mosaico asociado a engrosamiento septal liso y una banda atelectásica en sus mamas base. Esqueleto torácico sin lesiones destructivas.
Impresión: Examen sin evidencias de tromboembolismo pulmonar. Cardiomegalia, asociada a signos de congestión pulmonar. Leve a moderado derrame pleural. Leve cantidad de derrame pericárdico. Dilatación del tronco arteria pulmonar, que puede estar en contexto de hipertensión pulmonar. Masa hipodensa paracardíaca derecha, parcialmente caracterizable en este protocolo de estudio.